Hallazgos: Árbol traqueo-bronquial principal permeable. No se observa focos de condensación. Han aumentado en número y en tamaño los numerosos nódulos pulmonares sólidos bilaterales. A modo representativo, los de mayor tamaño ubicados en el LSD miden hasta 11 mm (previamente 5 mm, imagen 69), los del LSI hasta 9 mm (previamente 4 mm, imagen 143) y los del LII hasta 9 mm (previamente 3 mm, imagen 193). Algunos de los nuevos nódulos se ubican principalmente en el LSI y miden hasta 6 mm. Enfisema paraseptal apical leve, sin cambios. Sutura y banda de retracción apical derecha sin cambios. Opacidades en banda atelectásicas y suturas en el LSD, LID y língula. Engrosamiento pleural irregular posterior en el segmento superior del LID de 5 x 20 mm en relación a pequeño nódulo subpleural visible en estudio previo. Superficie pericárdica sin alteraciones. Corazón de tamaño normal. Grandes vasos mediastínicos de calibre y trayecto normales. No se observa linfonodos mediastínicos o hiliares aumentados de tamaño. Esqueleto torácico sin lesiones infiltrativas evidentes. Hernias hiatal y diafragmática posterior izquierda, sin cambios.
Impresión: Aumento de tamaño y número de los nódulos pulmonares bilaterales compatibles con metástasis. Engrosamiento pleural posterior en el LID no evidente en examen previo. Resto sin del examen sin cambios significativos.